TOMOGRAFÍA COMPUTADA DE TÓRAX

DESCRIPCIÓN DE HALLAZGOS:
Árbol tráqueo-bronquial principal permeable. Grandes vasos mediastínicos de trayecto y calibre normal. El tronco de la arteria pulmonar mide 24mm. La Aorta ascendente mide 26mm y su porción descendente mide 22mm. Calcificaciones parietales aorticas. Pulmones moderadamente insuflados, sin imágenes de condensación. Atelectasias subsegmentarias bibasales. No se observan nódulos, derrame pleural ni linfonodos mediastínicos aumentados de tamaño. Corazón de tamaño normal.

IMPRESIÓN DIAGNÓSTICA:
Atelectasias subsegmentarias bilaterales.